TC DE TÓRAX
HALLAZGOS: Árbol traquebronquial principal permeable hasta bronquios subsegmentarios. No se observan imágenes de condensación. Engrosamiento bronquial difuso, asociado a bronquiectasias bilaterales, mayormente quísticas y algunas cilíndricas, de distribución periférica, mayor en segmento apical del LSD y língula, con contenido denso, que posiblemente corresponda a contenido mucoso. Numerosos nódulos centrolobulillares bilaterales, mayor basal derecho, algunos en disposición en árbol en brote, asociado a impactación mucosa bronquiolar distal. Varios nódulos cavitados comunicados con la vía aérea periférica, con contenido denso. Opacidades lineales, en banda hacia el lóbulo superior derecho, de aspecto cicatricial. Superficies pleurales y pericardio sin alteraciones. Corazón de tamaño normal. Grandes vasos mediastínicos de trayecto y calibre normales. No se observan linfonodos mediastínicos aumentados de tamaño. Esqueleto torácico sin lesiones traumáticas ni destructivas.
IMPRESIÓN: Enfermedad de la vía aérea, caracterizada por bronquiectasias, engrosamiento bronquial, nódulos centrolobulillares e impactación mucosa, con algunos nódulos cavitados comunicados a la vía aérea periférica. Considerar infección por micobacteria atípica. Cambios cicatriciales apicales derechos.